Informe de TC de tórax
Hallazgos: Tráquea y bronquios permeables, de calibre conservado. Escasas secreciones en la tráquea. Parénquima pulmonar de estructura normal, sin focos de condensación ni nódulos mayores de 3 mm. Opacidades lineales de aspecto hipoventilatorio basal bilateral. Grandes vasos de trayecto y calibre conservado. Corazón de tamaño normal. Pericardio sin alteraciones. Linfonodos hiliares y mediastínicos normales.
Impresión diagnóstica: Examen sin hallazgos significativos.